INFORME DE TC DE TÓRAX

DESCRIPCIÓN DE HALLAZGOS:
Árbol tráqueo-bronquial principal permeable. Grandes vasos mediastínicos de trayecto y calibre normales. Pulmones sin imágenes de condensación. Pequeños nódulos poligonales subpleurales derechos de 3 mm, pudieran corresponder a linfonodos. No se observa derrame pleural. No se observa linfonodos mediastínicos aumentados de tamaño. Linfonodos hiliares de hasta 7 mm, inespecíficos. Corazón de tamaño normal. Esqueleto torácico sin lesiones destructivas. Disminución difusa de la densidad hepática.

IMPRESIÓN:
TC de tórax sin hallazgos significativos. Esteatosis hepática difusa.